TC de tórax
Hallazgos: Vía aérea central permeable. No se observa focos de condensación. Pequeños nódulos pulmonares periféricos bilaterales de hasta 4 mm, sin cambios. No han aparecido nuevos nódulos. Cambios postquirúrgicos de lobectomía superior derecha. No se observa derrame pleural ni neumotórax. Corazón de tamaño normal. No se observa derrame pericárdico. Grandes vasos mediastínicos de trayecto y calibre normales. Tronco de la arteria pulmonar de calibre normal, mide 23 mm. No se observa linfonodos mediastínicos aumentados de tamaño. Dos nódulos hipodensos tiroideos derechos de hasta 6 mm. No se observa lesiones óseas infiltrativas. Cambios degenerativos en columna dorsal. Reservorio de quimioterapia en el espesor del tejido subcutáneo de la región pectoral izquierda con extremo distal en tronco venoso braquiocefálico izquierdo.
Impresión diagnóstica: Estabilidad de los pequeños nódulos pulmonares bilaterales. Nódulos tiroideos derechos.